Tomografía computada de tórax

Hallazgos:
Árbol traqueo-bronquial principal permeable. Imagen nodular de 5 mm en el lumen del bronquio para el segmento basal lateral del lóbulo inferior izquierdo, con extensión a bronquios subsegmentarios. Signos de lobectomía superior izquierda. El nódulo de vidrio esmerilado del segmento posterior del lóbulo superior derecho ha desaparecido. Ha aparecido un nódulo en vidrio esmerilado de 7 mm (imagen 83) en el segmento anterior del lóbulo superior derecho. El resto de los nódulos pulmonares bilaterales se han mantenido estables. Persiste el enfisema de predominio centrolobulillar y en lóbulos superiores bilateral leve. Opacidades en vidrio esmerilado en el segmento apical del LSD sin cambios respecto a examen previo. No se observa nódulos en superficies pleurales ni pericárdica; no se identifica derrame. Corazón de tamaño conservado. Grandes vasos mediastínicos de trayecto y calibre normales. Ateromatosis parcialmente calcificada de la aorta, con placas hipodensas de superficie ulcerada en la aorta descendente. No se observa adenopatías mediastínicas o hiliares mayores de 10 mm. Espondilosis dorsal y resto del esqueleto torácico sin lesiones destructivas.

Impresión diagnóstica:
Nódulo en vidrio esmerilado de reciente aparición en segmento anterior del lóbulo superior derecho, de naturaleza indeterminada. Se sugiere controlar en 6 a 12 meses. Resolución del nódulo pulmonar del segmento posterior del lóbulo superior derecho. Restantes nódulos y opacidades pulmonares sin cambios. Nódulo endobronquial basal lateral del lóbulo inferior izquierdo de naturaleza indeterminada. Enfisema pulmonar. Ateromatosis aórtica.